TC de tórax

ANTECEDENTES CLÍNICOS: Disnea, dolor torácico, antecedente de TEP masivo. Se compara con examen de 21/’01/2017 HALAZGOS: Examen con buena visualización de la arteria pulmonar y sus ramas. No se le logran opacificar adecuadamente las cámaras cardíacas izquierdas. No se observan defectos de llene en el árbol arterial pulmonar compatibles con trombos. Tronco de la arteria pulmonar de 26 mm de diámetro. Grandes vasos mediastínicos de calibre y trayecto normal. Ateromatosis aórtica calcificada Corazón de tamaño normal. Leve derrame pericárdico No se observan adenopatías mediastínicas. Superficies pleurales sin alteraciones. Árbol traqueo-bronquial principal permeable. No se observan nódulos pulmonares sospechosos. Finas opacidades lineales y en vidrio esmerilado periféricas en sitios de decúbito de ambos campos pulmonares, probablemente por hipoinsuflación. Esqueleto óseo torácico sin lesiones destructivas.

Impresión:
Examen sin evidencias de tromboembolismo pulmonar. Discreto derrame pericárdico sin cambios. Ateromatosis aórtica calcificada.